Informe de TC de tórax

Descripción de hallazgos:
Árbol traqueo-bronquial principal permeable. No se observa focos de condensación. Pequeño nódulo de 2 mm pericisural derecho (imagen 142), posiblemente corresponda a linfonodo intrapulmonar. No se observa nódulos mayores de 4 mm. Superficies pleurales y pericardio sin alteraciones. Corazón de tamaño normal. Grandes vasos mediastínicos de trayecto y calibre normales. No se observa linfonodos mediastínicos aumentados de tamaño. Esqueleto torácico sin lesiones traumáticas ni infiltrativas evidentes.

Impresión:
Sin evidencias de diseminación secundaria.